INFORME DE TC DE TÓRAX

HALLAZGOS:
Árbol tráqueo-bronquial principal permeable. Tráquea levemente desplazada hacia la derecha en su tercio medio por un voluminoso nódulo tiroideo izquierdo de aproximadamente 35 mm de diámetro, solido-quístico, multitabicado, de realce heterogéneo, con algunas calcificaciones lineales en su interior, que se extiende al mediastino superior prevascular. Pequeños nódulos hipodensos en el lóbulo tiroideo derecho . No se observa imágenes de condensación ni nódulos sospechosos. Superficies pleurales y pericardio sin alteraciones. No se observa derrame pleural. Grandes vasos mediastínicos de trayecto y calibre normal. Compresión del origen de la vena yugular interna izquierda, por el nódulo tiroideo izquierdo descrito. Corazón de tamaño normal. No se observa linfonodos mediastínicos aumentados de tamaño. No se observan lesiones traumáticas del esqueleto torácico. Múltiples imágenes hipodensas pequeñas en el esqueleto axial, algunas con destrucción de la cortical.

IMPRESIÓN:
Nódulo tiroideo izquierdo, con las características descritas. Múltiples lesiones hipodensas del esqueleto axial, inespecíficas, que se sugiere estudiar en forma dirigida.